Hallazgos: Árbol tráqueo-bronquial principal permeable. Aorta descendente de diámetro 19mm, el tercio distal con dilatación fusiforme hasta 39mm. Resto de vasos mediastínicos de trayecto y calibre normal. Pulmones poco insuflados, opacidad en vidrio esmerilado aislada en segmento lateral LM, banda cicatrizal unión segmentos basales posterior y lateral pulmón derecho. Banda cicatrizal de 22 x 30mm en lingula y unión de segmentos basales posterior y laterales a izquierda, sin imágenes de condensación ni nódulos. No se observa derrame pleural. No se observa linfonodos mediastínicos aumentados de tamaño. Incremento del tejido adiposo mediastinico con aspecto de lipomatosis. Corazón de tamaño normal. Pericardio levemente engrosado.
Impresión: Atelectasias planas de predominio basal bilateral. Aneurisma aorta descendente. Leve engrosamiento pericardico, posiblemente inflamatorio.